Tomografía computada de tórax

Hallazgos:
Vía aérea principal permeable. Pulmones adecuadamente insuflados, no han aparecido focos condensación. Nódulo sólido en el segmento apicoposterior del lóbulo superior izquierdo (imagen 158) de 4 mm sin cambios significativos. No han aparecido otros nódulos sospechosos. Superficies pleurales lisas, no se identifica derrame pleural. Corazón de tamaño normal, sin derrame pericárdico. Grandes vasos mediastínicos de trayecto y calibre normales. No han aparecido adenopatías mediastínicas. No se identifica lesiones óseas destructivas en esqueleto torácico. Catéter de reservorio de quimioterapia en región pectoral derecha, con extremo distal en vena cava superior, sin cambios de posición.

Impresión diagnóstica:
Nódulo sólido en lóbulo superior izquierdo, sin cambios significativos.